Tomografía computada de tórax

Hallazgos:
Tubo endotraqueal bien posicionado. Árbol tráqueo-bronquial principal permeable. Áreas de aumento de la atenuación en vidrio esmerilado asociado a retículo intralobulillar y bronquiolectasias por tracción, lo que sugiere algún grado de organización. También se observa áreas de relleno alveolar distribuidas en el pulmon derecho y en focos de atenuación en vidrio esmeriladoen forma parcheada en el pulmon izquierdo. Enfisema paraseptal leve a nivel de ambos ápices pulmonares, con algunas bulas apicales a izquierda y una intraparenquimatosa en la base pulmonar derecha de 27 mm de diámetro. Moderado derrame pleural bilateral mayor a izquierda en donde determina pequeña atelectasia del lobulo inferior, de aspecto pasivo. Grandes vasos mediastínicos de trayecto y calibre normal. Linfonodos pretraqueales y en espacio prevascular de hasta 12 mm. Corazón de tamaño normal. Clips de revascularizacion cardiaca y alambres de esternotomia.

Impresión:
El compromiso pulmonar impresiona corresponder a un distress asimétrico con elementos sugerentes de fibrosis en el pulmón derecho. Derrame pleural bilateral.